Descripción de hallazgos:
Colección en relación a músculos esternocleidomastoideo y pectoral mayor. Articulación esternoclavicular y primera articulación estenocostal izquierda con distensión sinovial. Colección hidroaerea con burbujas de gas en su espesor de distribución irregular, en relacion al ápice pulmonar izquierdo, mide aproximadamente 7 x 2,7 x 6 cm., sin evidente realce parietal. Enfisema paraseptal moderado a severo de predominio en lóbulos superiores, no se demostro masas ni areas de condensación pulmonar. Placas cálcicas parietales aórticas y coronarias Atelectasias subsegmentarias en LSI y ambos lóbulos inferiores. Árbol tráqueo-bronquial principal permeable. Grandes vasos mediastínicos de trayecto y calibre normal. No se observa linfonodos mediastínicos aumentados de tamaño. Adenopatia hiliar izqerda de 10 mm. Corazón de tamaño normal.

Impresión diagnóstica:
Los hallazgos descritos son compatibles con absceso intramuscular, asociado a signos de artritis séptica esternoclavicular. Colección pleural en relación al ápice pulmonar izquierdo. Enfisema pulmonar. Ateromatosis aortica y coronaria.